Informe de TC de tórax

Hallazgos:
Se logra adecuado contraste de arteria pulmonar. Arteria pulmonar y sus ramas lobares y segmentarias permeables, de calibre y trayecto conservados, sin imágenes intraluminales sugerentes de trombos. La relacion ventriculo derecho ventriculo izquierdo es menor a 1. Aorta de trayecto y calibre normales, con ateromatosis calcica. Linfonodos mediastinicos calcificados. Tráquea y bronquios principales permeables. Imagen nodular de 10 mm, en pared declive del bronquio principal derecho, que puede corresponder a secreción a este nivel. Múltiples nódulos pequeños centrolobulillares y sub pleurales que predominan e los vértices pulmonares, asociado a áreas de enfisema centrolobulillar y paraseptal y tractos parenquimatosos de aspecto cicatrizal en base derecha.

Impresión:
Exámen sin signos actuales de TEP hasta ramas segmentarias. Los hallazgos descritos en el parenquima pulmonar se correlacionan con su antecedente de silicosis